TC de tórax

Descripción de hallazgos:
Tráquea y bronquios permeables, de calibre normal. Disminución de volumen y banda de aspecto cicatricial en el lóbulo superior izquierdo y en el lóbulo inferior derecho, en este último asociado a un nódulo paracisural, completamente calcificado, cambio que estaban presentes en estudio previo y no presentan variaciones. No se observan focos de condensación ni signos de de enfermedad pulmonar intersticial. Superficies pleurales normales, sin derrame. Grandes vasos de trayecto y calibre conservado. El tronco de la arteria pulmonar mide 26 mm. Corazón de tamaño normal. Pericardio sin alteraciones. Linfonodos hiliares y mediastínicos y normales. Esófago levemente aumentado de calibre.

Impresión:
Cambios cicatriciales en ambos pulmones, sin cambios al comparar con estudio previo. Leve dilatación esofágica.